TC de tórax

Hallazgos:
Se obtuvo buena representación del tronco y las ramas de la arteria pulmonar. No se observan defectos de llenado sugerentes de trombos. Arteria pulmonar aumentada de calibre alcanza hasta 38 mm. El calibre de las arterias bronquiales se encuentra dentro de lo normal. Corazón aumentado de tamaño en las cavidades derechas. La relación VD/VI es mayor de 1 y hay desviación del septo interventricular a la izquierda. Dilatación de las venas cavas con reflujo a la vena cava inferior. Derrame pericárdico leve. Masa en el lobulo segmento superior del lobulo inferior izquierdo, de borde espiculados, que contacta la cisura, y que mide 4.4 x 4.0 x 3.6 cm en su diámetros principales. Moderado enfisema centrolobulillar mayor en los lóbulos superiores. Engrosamiento bronquial bilateral. Pequeña hernia hiatal por deslizamiento. Derrame pleural laminar derecho. Líquido libre intra-abdominal. Esplenomegalia

Impresión diagnóstica:
Examen negativo para TEP. Masa pulmonar izquierda de aspecto neoplásico. Signos de hipertensión pulmonar. Derrame pericárdico leve. Derrame pleural derecho leve. Esplenomegalia. Líquido libre intra-abdominal